TOMOGRAFÍA COMPUTADA DE TÓRAX

HALLAZGOS:
Arteria pulmonar permeable y de calibre normal, al igual que sus ramas segmentarias , sin defectos de llene sugerentes de TEP. Aorta permeable y de calibre normal. Corazon de tamaño conservado sin derrame pericardico. Campos pulmonares modedradamente expandidos con fdenomenos hipoventilatorios en ambas bases sin imágenes de condensación. Se identifican algunas adenopatias en ambos hilios especialmente izquierdo. No hay derrame pleural. Incidentalmente se observa esplenomegalia

IMPRESIÓN:
Examen negativo para TEP Adenopatías hiliares. Esplenomegalia